Informe de TC de tórax
Descripción de hallazgos: Vía aérea principal permeable. Engrosamiento difuso de las paredes bronquiales. Destaca un engrosamiento de la pared anterior del bronquio para el lóbulo superior derecho de aproximadamente 7 mm de espesor x 16 mm de longitud, que determina estenosis del lumen a este nivel, que alcanza un diámetro mínimo de 3 mm. No se observa focos de condensación ni nódulos pulmonares sospechosos. Imagen quística pulmonar de 16 mm en el segmento basal posterior del lóbulo inferior izquierdo, inespecífica. No se observa derrame pleural. Grandes vasos mediastínicos de calibre conservado, con placas de ateroma parcialmente calcificadas en la pared aórtica. Corazón de tamaño normal. Extensas calcificaciones y stent en arterias coronarias. No se observa derrame pericárdico. Calcificación del anillo mitral. Adelgazamiento e imagen lineal hipodensa subendocárdica en la región apical del VI. No se observa adenopatías mediastínicas. Linfonodo hiliar derecho de 9 mm. Nódulo nódulos tiroideos izquierdos, uno de ellos calcificado. Esqueleto sin lesiones destructivas.
Impresión: Engrosamiento parietal focal del bronquio lobar superior derecho, que pudiera ser de origen neoplásico. Se sugiere estudiar dirigidamente. Pequeña adenopatía hiliar derecha. Secuelas isquémicas apicales en VI. Ateromatosis aortocoronaria.